TC de tórax

Hallazgos:
Examen técnicamente adecuado, con buena opacificación de la arteria pulmonar y sus ramas. Se observa un defecto de llene asociado a dilatación de una rama segmentaria para el lóbulo medio, compatible con un trombo. Tronco de la arteria pulmonar de 26 mm de diámetro. Cámaras cardiacas de tamaño conservado, con relación VD/VI < 1. Grandes vasos mediastínicos sin alteraciones. No se observan linfonodos mediastínicos aumentados de tamaño. Superficies pleurales y pericardio sin alteraciones. Árbol traqueo-bronquial principal permeable. Pulmones adecuadamente insuflados, sin imágenes de condensación ni nódulos. Finas opacidades reticulares periféricas en áreas de decúbito, posiblemente hipoventilatorias. Esqueleto torácico sin lesiones.

Impresión:
Tromboembolismo pulmonar de aspecto agudo de rama segmentaria para el lóbulo medio, sin signos de sobrecarga ventricular derecha.